Hallazgos:
Examen técnicamente adecuado, con buena opacificación de la arteria pulmonar y sus ramas. No se observan defectos de llene en las ramas de la arteria pulmonar compatibles con trombos. Tronco de la arteria pulmonar de 20 mm de diámetro. Corazón de tamaño conservado, con relación VD/VI < 1. Ateromatosis calcificada coronaria y aórtica. Grandes vasos mediastínicos de trayecto normal. No se observan linfonodos mediastínicos aumentados de tamaño. No se aprecia derrame pleural ni neumotórax. Artefacto de movimiento clínica evaluación del parénquima pulmonar. Tráquea y bronquios principales permeables. Consolidación del lóbulo inferior izquierdo de 4 cm. Atelectasias subsegmentarias en língula y basal bilateral. Esqueleto torácico sin lesiones de aspecto agresivo. Hernia hiatal.

Impresión:
Consolidación del lóbulo inferior izquierdo. Examen sin evidencia de tromboembolismo pulmonar. Ateromatosis aórtica y coronaria.